TOMOGRAFÍA COMPUTADA DE TÓRAX

DESCRIPCIÓN DE HALLAZGOS:
Resolución del neumotórax izquierdo y de las atelectasias de ambos lóbulos inferiores. Vía aérea principal permeable. No se observa focos de condensación ni nódulos sospechosos mayores de 4 mm. Pequeña opacidad nodular subpleural de 3 mm en lóbulo inferior derecho (imagen 142), que no ha variado significativamente de tamaño, inespecífico. Fina banda atelectásica pericisural izquierda, de aspecto residual. Superficies pleurales y pericardio sin alteraciones. Grandes vasos del mediastino de calibre conservado. Corazón de tamaño normal. Ya no se observan enfisema de las partes blandas de la pared torácica. Esqueleto torácico sin lesiones traumáticas o destructivas.

IMPRESIÓN:
Se han resuelto el neumotórax izquierdo y las atelectasias bibasales. Resto del estudio sin hallazgos patológicos significativos.